TOMOGRAFÍA COMPUTADA DE TÓRAX

HALLAZGOS:
Árbol traqueo-bronquial principal permeable. Bandas atelectásicas en el lóbulo medio. Pequeño nódulo de 2 mm en el segmento apical del lóbulo superior derecho (imagen 80). No se observa nódulos pulmonares mayores de 5 mm. Varios pequeños nódulos pulmonares derechos calcificados, benignos. Sin imágenes de condensación. Superficies pleurales y pericardio sin alteraciones. Corazón de tamaño normal. Calcificaciones coronarias. Grandes vasos mediastínicos de trayecto y calibre normales. Algunas placas ateromatosas calcificadas en el arco aórtico. No se observa linfonodos mediastínicos aumentados de tamaño. Esqueleto torácico sin lesiones. Severa dilatación de la vía biliar intra y extrahepática, relación con diagnóstico de referencia; algunas adenopatías en el hilio hepático. Nódulo hipodenso renal derecho, posiblemente quístico, de 28 mm.

IMPRESIÓN:
Sin evidencias de diseminación secundaria. Ateromatosis aortocoronaria.